INFORME DE TC DE TÓRAX
HALLAZGOS: Adecuado contraste de la arteria pulmonar y sus ramas. Dilatación y defectos de llenado en ramas para los segmentos anterior y posterior del lóbulo superior derecho, superior del lóbulo inferior izquierdo y língula, con extensión ramas subsegmentarias y en rama subsegmentaria basal posterior del lóbulo inferior derecho, compatibles con trombos. Tronco de la arteria pulmonar de calibre normal, mide 30 mm. Corazón de tamaño aumentado por dilatación de cámaras cardíacas derechas, siendo la relación VD/VI mayor de 1. No se observa derrame pericárdico. Calcificaciones en arteria coronaria izquierda. No se observa derrame pleural ni adenopatías mediastínicas. Vía aérea principal permeable. No se observa focos de condensación ni nódulos de carácter sospechoso. Sin lesiones óseas de carácter agresivo.
IMPRESIÓN: Tromboembolismo pulmonar segmentario y subsegmentario bilateral de aspecto agudo, con dilatación de cámaras cardíacas derechas, lo que pudiera reflejar sobrecarga. Ateromatosis coronaria.